Tomografía computada de tórax
Hallazgos: Árbol traqueo-bronquial principal permeable. No se observan focos de condensación. Nódulo sólido de 4 mm (imagen 191) en el segmento basal anteromedial del lóbulo inferior izquierdo. Trazas de enfisema centrolobulillar. No se observa derrame pleural. Corazón de tamaño normal. Superficie pericárdica sin alteraciones. Grandes vasos mediastínicos de trayecto y calibre normales. Mínima ateromatosis aórtica. No se observan adenopatías mediastínicas. No se observan lesiones óseas traumáticas ni destructivas en esqueleto axial. Algunos cambios degenerativos dorsales. Lesión hepática nodular hipodensa de 15 mm.
Impresión diagnóstica: Trazas de enfisema centrolobulillar. Pequeño nódulo pulmonar de naturaleza indeterminada. Mínima ateromatosis aórtica. Nódulo hepático hipodenso, se sugiere estudiar de forma dirigida.